Hallazgos:
Vía aérea principal permeable. Engrosamiento bronquial. Enfisema paraseptal sustancial y centrolobulillar confluente, moderado. Masa pulmonar de 48 mm en el segmento posterior en el LSD, y múltiples nódulos bilaterales de distintos tamaños, homogéneos y de contorno irregular otros lobulados, la mayoría de ellos bien delimitados, de predominio periférico, con mayor número en las bases pulmonares. moderado engrosamiento bronquial derecho en el lóbulo medio y lóbulo inferior asociado a engrosamiento de septos interlobulillares. Vidrio esmerilado bilateral, de distribución periférica y predominio basal, asociado a retículo intralobulillar y algunas bronquiolectasias. No se observa derrame pleural ni pericárdico. Corazón de tamaño normal. Ateromatosis cálcica de vasos coronarios. El tronco de la arteria pulmonar mide 35 mm. Resto de los grandes vasos mediastínicos de calibre normal, permeables. Ateromatosis aórtica. Adenopatías cervical inferior derecha, paratraqueales superior derecha e inferiores bilaterales, subcarinales, hiliar izquierda, algunas con centro hipodenso, que miden hasta 28 mm de diámetro (paratraqueal derecha). El compromiso adenopático del hilio derecho es confluente y de aspecto infiltrativo, disminuye de calibre el bronquio central y segmentarios del lóbulo medio, y el bronquio para los segmentos basales del lóbulo inferior. Hernia diafragmática posterior derecha con contenido adiposo. No se observan lesiones óseas traumáticas ni destructivas. Quiste renal derecho de 36 mm de aspecto simple.

Impresión:
Masa y nódulos pulmonares bilaterales de aspecto neoplásico. Adenopatías mediastínicas e hiliares bilaterales compatibles con diseminación secundaria. Adenopatía cervical inferior derecha. Signos de linfangitis carcinomatosa derecha. Enfisema pulmonar moderado. Enfermedad pulmonar intersticial con predominio retículo y vidrio esmerilado, posiblemente asociada al tabaco (neumonía intersticial descamativa). Dilatación de la arteria pulmonar. Ateromatosis aortocoronaria.